TC DE TÓRAX

DESCRIPCIÓN DE HALLAZGOS:
Vía aérea principal permeable. Impactaciones mucosas en la vía aérea periférica del lóbulo medio. No se observa focos de condensación. Tenue foco de vidrio esmerilado peribroncovascular en el segmento basal lateral del lóbulo inferior derecho. No se identifica nódulos pulmonares de carácter sospechoso, tampoco derrame pleural. Grandes vasos mediastínicos permeables y de calibre conservado. Corazón de tamaño conservado. No se observa derrame pericárdico, tampoco se observaron adenopatías. Glándula tiroides heterogénea, destacando un nódulo a izquierda de 17 mm, que comprime la vena yugular interna. Sin lesiones óseas de carácter destructivo.

IMPRESIÓN DIAGNÓSTICA:
Sin evidencia de diseminación torácica. Tenue foco de vidrio esmerilado del lóbulo inferior derecho, que puede ser de origen inflamatorio. Nódulo tiroideo izquierdo, sin cambios significativos.